HALLAZGOS:
Vía aérea principal permeable. No se observa focos de condensación. Nódulos sólidos pulmonares bilaterales, sin variación en número ni tamaño respecto a examen previo. Cambios de aspecto post actinico en LSD y LM con elementos de fibrosis periferica, sin cambios. No se observa derrame pleural ni neumotórax. Aumento de calibre de la arteria pulmonar, mide 40 mm. Corazón de tamaño normal. Linfonodos mediastínicos de forma y tamaño normales. Cambios degenerativos de columna dorsal, fracturas costales derechas sin cambios. No se aprecian lesiones óseas de aspecto agresivo.

IMPRESIÓN:
Nódulos pulmonares bilaterales sin cambios de tamaño. Resto del examen sin cambios significativos que consignar.